TOMOGRAFÍA COMPUTADA DE TÓRAX

DESCRIPCIÓN DE HALLAZGOS:
Árbol tráqueo bronquial principal permeable. Opacidades en vidrio esmerilado de localización predominantemente bibasal, distribución parcheada, tanto peribroncovascular como periférica, junto con algunos pequeños focos periféricos en lóbulos superiores. No se identifica panalización. No se observa imágenes de condensación ni nódulos de carácter sospechoso. Superficies pleurales y pericardio sin alteraciones. Corazón de tamaño normal. Grandes vasos mediastínicos de calibre y trayecto normales. No se observa linfonodos mediastínicos aumentados de tamaño. Esqueleto torácico sin lesiones destructivas evidentes. Hernia hiatal por deslizamiento. Imagen nodular de aproximadamente 15 mm en la mama izquierda.

IMPRESIÓN:
Enfermedad pulmonar difusa no fibrosante, caracterizada por vidrio esmerilado. Entre los diagnósticos diferenciales considerar origen infeccioso y neumonia organizada. Parece menos probable una neumonia intersticial no específica (NSIP). Indispensable controlar.